Informe de TC de tórax

Hallazgos:
Árbol tráqueo-bronquial principal permeable. Tubo endotraqueal bien posicionado. Sonda nasogástrica bien posicionada. Grandes vasos mediastínicos de trayecto y calibre normal. Placas de ateroma calcificadas en arco aórtico y arterias coronarias. Catéter venoso con su lúmen distal en VCS. Derrame pleural moderado bilateral, sin realce pleural. Pulmones de arquitectura normal, con atelectasia pasiva con broncograma aereo en ambos lóbulos inferiores. Numerosos linfonodos paratraqueles, de tamaño inferior a 10 mm. Corazón de tamaño normal.

Impresión:
Derrame pleural moderado bilateral asociado a condensación y atelectasias en ambos lóbulos inferiores. Ateromatosis aórtica y de arterias coronarias.